Tomografía computada de tórax
Descripción de hallazgos: Examen técnicamente adecuado, con buena opacificación de la arteria pulmonar y sus ramas. Múltiples defectos de llene intraluminales en las ramas arteriales pulmonares segmentarias y subsegmentarias, compatibles con trombos. Se ubican en ramas de los segmentos anterior, apical, posterior del LSD, anterior del LSI, superior y basales del LID, lingular, anterior, y basales del LII. Tronco de la arteria pulmonar de 28mm de diámetro. Cámaras cardiacas aumentadas de tamaño, con predominio de cavidades izquierdas y con relación VD/VI < 1. Grandes vasos mediastínicos sin alteraciones. No se observan linfonodos mediastínicos aumentados de tamaño. Superficies pleurales y pericardio sin alteraciones. Árbol traqueo-bronquial principal permeable. Atelectasias bibasales, mayores a derecha. No se observan imágenes de condensación ni nódulos sospechosos. Colelitiasis, observando dos cálculos, el mayor de 18mm. Leve neumoperitoneo, con presencia de algunas burbujas de gas en mediastino. Aumento de la densidad del tejido adiposo pericolico en epigastrio, inespecifico.
Impresión: Tromboembolismo pulmonar bilateral multisegmentario. Cardiomegalia.